TC de tórax

Hallazgos:
Árbol tráqueo-bronquial permeable. Engrosamiento bronquial perihiliar bilateral. No se observa focos de condensación. Atelectasia cicatricial apical- posterior del LSI asociada a bandas parenquimatosas con un componente pseudonodular de 20 mm de diámetro, adyacente al mediastino. Nódulos pulmonares sólidos en el segmento basal lateral del LID de 5 mm de diámetro y de 3 mm de diámetro en la língula. Pequeñas áreas de opacidades intersticiales lineales en las regiones anteriores de ambos lóbulos superiores. Superficies pleurales y pericardio sin alteraciones. Corazón de tamaño normal. Grandes vasos mediastínicos de calibre y trayecto normal. Ateromatosis cálcica de la aorta, válvula aórtica y en coronarias. No se observan linfonodos mediastínicos aumentados de tamaño. Pequeña hernia de Bochdalek izquierda, con contenido adiposo. Cambios degenerativos de la columna dorsal, sin evidencia de lesiones traumáticas o infiltrativas evidentes.

Impresión:
Atelectasia cicatricial en el segmento ápico posterior del lóbulo superior izquierdo asociado a engrosamiento nodular adyacente al mediastino. Leve engrosamiento bronquial perihiliar bilateral. Nódulos pulmonares en el LID y língula inespecíficos. Ateromatosis aórtica y en la válvula aórtica.